HALLAZGOS: Vía aérea principal permeable. No se observa imágenes de condensación ni nódulos sospechosos. Bandas atelectásicas basales izquierdas sin cambios. No se aprecia derrame pleural ni pericárdico. Corazón de tamaño normal. Grandes vasos mediastínicos permeables, de calibre normal. Persisten las pequeñas adenopatías de las cadenas mamarias internas de hasta 4 mm. Esqueleto torácico no presenta lesiones óseas traumáticas ni destructivas. Nódulo tiroideo de 7 mm en el lóbulo derecho. Catéter de reservorio ubicado en el plano subcutáneo de la región pectoral derecha, con extremo distal en vena cava superior.
IMPRESIÓN DIAGNÓSTICA: Estabilidad de las pequeñas adenopatías en cadenas mamarias. Nódulo tiroideo derecho.